Tomografía computada de tórax

Hallazgos:
Examen técnicamente adecuado, con buena opacificación de la arteria pulmonar y sus ramas. No se observan defectos de llene endovasculares en el árbol arterial pulmonar compatibles con trombos. Tronco de la arteria pulmonar de 27 mm de diámetro. Relación VD/VI < 1. Ambos valores en rango normal. Corazón de tamaño normal. Grandes vasos mediastínicos sin alteraciones. No se observan linfonodos mediastínicos aumentados de tamaño. Árbol traqueo-bronquial principal permeable. Foco de consdensación en segmentos basal posterior y basal lateral del LID. Atelectasias subsegmentarias en el LII. Leve derrame pleural bilateral. Esqueleto torácico sin lesiones. Leve enfisema subcutáneo de la pared abdominal anterior.

Impresión:
Examen sin evidencias de tromboembolismo pulmonar. Foco de condensación del LID. Leve derrame pleural bilateral.